Tomografía computada de tórax
Hallazgos: Árbol tráqueo bronquial principal permeable. No se observan imágenes de condensación. Dos nódulos pulmonares de 3 mm en el segmento superior del lóbulo inferior izquierdo, sin cambios del 2012. Nódulo de 5 mm en segmento posterior del lóbulo superior derecho, sin cambios. Estructuras vasculares y mediastínicas de trayecto y calibre normales. No se observa linfonodos mediastínicos aumentados de tamaño. Cámaras cardiacas de tamaño normal. En ambos pulmonares se observan unos focos aislados de densidades reticulares intra lobulillares, asociadas a bronquiectasias por tracción sugerentes de fibrosis, sin cambios significativos.